Tomografía computada de tórax

Hallazgos:
Vía aérea central permeable. Parénquima pulmonar poco insuflado, presentando extensas opacidades de relleno alveolar con broncograma aéreo en lóbulo inferior derecho, y lóbulo medio. Trazas de enfisema. Algunas opacidades centrolobulillares agrupadas en el lóbulo superior izquierdo con características de foco de bronquiolitis. Derrame pleural derecho de moderada cuantía asociado a engrosamiento circunferencial de la hojas pleurales, que han aumentado con respecto estudio previo. Corazón aumentado de tamaño, cicatriz adelgazada antero septal apical del VI. Calcificaciones y presencia de stent en arterias coronarias. Aorta torácica de calibre normal. Arteria pulmonar dilatada, mide 33 mm. Poliadenopatías mediastínicas paratraqueales, subcarinales y en hilios pulmonares, que han aumentado de tamaño, por ejemplo una adenopatía paratraqueal derecha alcanza 22 mm versus 19 mm en estudio previo.

Impresión:
Derrame pleural derecho organizado, que ha aumentado con respecto a estudio previo. Opacidades de relleno alveolar de predominio en lóbulo inferior derecho, que se han incrementado. Focos de bronquiolitis en lóbulo superior izquierdo. Aumento de tamaño de las adenopatías mediastínicas e hiliares multicompartimentales. Cardiopatía coronaria, secuela de infarto del territorio de la DA. Signos de hipertensión pulmonar. Vía venosa central derecha con extremo del catéter en aurícula derecha.